INFORME DE TC DE TÓRAX

HALLAZGOS:
Vía aérea principal permeable. No se observa focos de condensación. Nódulo sólido paracisural de 3 mm en segmento medial del lóbulo medio. No se observa derrame pleural ni neumotórax. Línea de grandes vasos mediastínicos de trayecto y calibre normales. Corazón de tamaño normal. No se observa linfonodos mediastínicos mayores de 10 mm.

IMPRESIÓN DIAGNÓSTICA:
Pequeño nódulo pulmonar de lóbulo medio de naturaleza indeterminada, posiblemente linfonodo intrapulmonar